Tomografía computada de tórax
Descripción de hallazgos: Árbol traqueo-bronquial principal permeable. Extenso enfisema centrolobulillar y panlobar de predominio en el lóbulo inferior izquierdo. Opacidades reticulo nodurales, asociado a áreas en vidrio esmerilado en lóbulo superior derecho, con un pequeño foco de condensación en el segmento anterior de este mismo lóbulo. Disminución de volumen lingular y bandas atelectasicas bibasales. Superficies pleurales y pericardio sin alteraciones. Corazón de tamaño normal. Grandes vasos mediastínicos de trayecto y calibre normales, con extensa ateromatosis de la aorta. No se observan linfonodos mediastínicos aumentados de tamaño.
Impresión: Condensación del segmento anterior del lóbulo superior derecho. Signos de enfisema centrolobulillar y panlobar de predominio izquierdo Atelectasia lingular y bandas atelectásicas bibasales